TC de tórax

Descripción de hallazgos:
Árbol tráqueo bronquial principal permeable. Pulmones adecuadamente insuflados, sin imágenes de condensaciones. Nódulo de 4 mm en el LSI ( imagen 34). Opacidad nodular en este mismo lóbulo de aspecto benigno. Superficies pleurales y pericardio sin alteraciones. Corazón de tamaño normal. Grandes vasos mediastínicos de trayecto y calibre normales. Pequeñas calcificaciones ateromatosis cálcica de arco aórtico y coronarias. Arteria pulmonar mide 28 mm. Se observan dos linfonodos aumentados de tamaño hasta 10 mm en su eje corto paratraqueales inferiores derechos. Pequeño linfonodos peri esofágicos menores de 10 mm. Engrosamiento difuso de la pared del esófago distal y unión gastroesofágica. Esqueleto torácico sin lesiones.

Impresión:
Pequeño nódulo pulmonar externa naturaleza indeterminada. Linfonodos mediastínicos aumentados de tamaño, de características inespecíficas. Engrosamiento difuso de la pared esofágica inferior y unión gastroesofágica.